TC de tórax
Hallazgos: Vía aérea principal permeable. Densidades lineales irregulares y algunas bronquiolectasias por tracción en ambos vértices pulmonares, de aspecto residual. Dos nódulos pulmonares poligonales subpleurales de 3 y 4 mm en segmento superior del lóbulo inferior izquierdo, con aspecto de linfonodos intrapulmonares. Opacidad focal de 7 mm subpleural en segmento basal posterior del lóbulo inferior izquierdo. No se observa derrame pleural ni neumotórax. Grandes vasos mediastínicos de trayecto y calibre normales. Corazón de tamaño normal. Linfonodos mediastínicos e hiliares de tamaño normal. Imágenes quísticas renales bilaterales de hasta 16 mm a derecha. Nódulo esplénico hipervascular de 8 mm. Esqueleto torácico sin lesiones.
Impresión: Nódulos pulmonares izquierdos, dos de ellos con aspecto de linfonodos y uno de naturaleza indeterminada. Imágenes quísticas renales bilaterales. Nódulo hipervascular esplénico que puede corresponder a hemangioma.